INFORME DE TC DE TÓRAX
HALLAZGOS: Tráquea y bronquios principales permeables. No se observa nuevos focos de condensación. Persisten los nódulos periféricos bilaterales, sin cambios significativos. Bandas retractiles apicales bilaterales sin cambios. Han aparecido algunas opacidades nodulares centrolobulillares en vidrio esmerilado en los segmentos basales posterior y lateral del lóbulo inferior izquierdo. Bandas atelectásicas bibasales. Derrame pleural bibasal laminar. Disminución de tamaño de la colección antes descrita en relación articulación esternoclavicular derecha. Drenaje fenestrado en el plano subcutáneo de la región supraesternal. Pequeña colección líquida extrapleural apical derecha, de menor tamaño respecto a estudio previo. Persisten las irregularidades de las superficies articulares del esternón y la clavícula derecha. Linfonodos mediastínicos menores de 10 mm. Pequeñas adenopatías hiliares derechas. Grandes vasos mediastínicos de calibre y trayecto normal. Corazón de tamaño normal. Sonda enteral avanzada a abdomen.
IMPRESIÓN: Disminución de tamaño y extensión de las colecciones esternoclavicular derecha y adyacentes. Derrame pleural bilateral leve. Aparición de focos de bronquiolitis infecciosa en lóbulo inferior izquierdo. Resto sin cambios significativos.